Hallazgos: Examen técnicamente adecuado, con buena opacificación de la arteria pulmonar y sus ramas. No se observan defectos de llene endovasculares en el árbol arterial pulmonar compatibles con trombos. Tronco de la arteria pulmonar de 25 mm de diámetro. Relación VD/VI < 1. Ambos valores en rango normal. Vía aérea principal permeable. Persiste discreto engrosamiento de las paredes bronquiales de los lóbulos inferiores con imagen aérea de 3 mm paratraqueal superior derecha. Persiste foco de condensación en el lóbulo inferior izquierdo de aproximadamente 50 mm en su diámetro mayor, de contornos mal definidos, con broncograma aéreo. Persisten las opacidades de relleno alveolar en la periferia de ambos lóbulos inferiores, que impresionan aumentadas en número y algunas con leve aumento de tamaño respecto a examen previo. Nodulos de distintos tamaños de distribución subpleural y peribroncovasculares aumentados en número y tamaño respecto a examen previo. No se observa derrame pleural ni neumotórax. Grandes vasos mediastínicos de trayecto y calibre normales. Corazón de tamaño normal. Adenopatía subcarinal de 12 mm y engrosamiento mal delimitado hiliar bilateral, sugerente de adenopatias. Resto sin variación.
Impresión: Examen sin evidencia de tromboembolismo pulmonar. Enfermedad pulmonar multifocal, lesion masiforme del LII y patrón nodular difuso, con progresión franca respecto a exámenes previos. El diagnostico diferencial incluye sarcoidosis y vasculitis.